Informe de TC de tórax

Hallazgos:
Árbol traqueo-bronquial principal permeable. Leve dilatación bronquial cilíndrica bilateral, especialmente en los lóbulos inferiores. No se observa imágenes de condensación ni nódulos pulmonares sospechosos. Superficies pleurales y pericardio sin alteraciones. Corazón de tamaño normal. Placas calcificadas en vasos coronarios. La aorta ascendente está dilatada hasta 40 mm. También hay dilatación de la raíz aórtica, la región sinusal mide 43 mm. Ateromatosis calcificada y no calcificada de aorta y troncos supraaórticos, con una placa hipodensa de superficie irregular en arco y origen de la arteria subclavia izquierda. No se observan adenopatías mediastínicas, hiliares ni axilares. Lesión de estirpe lipomatosa de 14 x 34 x 35 mm en sus ejes anteroposterior, transverso y cefalocaudal en el tejido subcutáneo profundo de la pared torácica anterolateral derecha, a la altura del sexto espacio intercostal, sin alteración de los planos profundos ni del tejido adyacente, bien delimitada, con una fina cápsula. Esqueleto torácico sin lesiones traumáticas ni infiltrativas evidentes. Mielolipoma suprarrenal derecho de 12 mm. Calcificación en el grupo caliciliar medio del riñón izquierdo de 6 mm. Pequeño defecto de la pared abdominal supraumbilical en la línea media con contenido adiposo.

Impresión:
Lesión de estirpe lipomatosa subcutánea en pared torácica anterolateral derecha, posiblemente lipoma. Dilatación de raíz aórtica y de aorta ascendente. Ateromatosis aortocoronaria y de troncos supraaórticos. Bronquiectasias bilaterales. Mielolipoma suprarrenal derecho. Nefrolitiasis izquierda.